Hallazgos:
Se obtiene contraste adecuado de la arteria pulmonar. No se observa imágenes de trombo hasta ramas segmentarias. Camaras cardiacas de tamaño normal. Arbol traqueobronquial permeable. Bandas atelectasicas bibasales. Derrame pleural bilateral laminar.